Informe de TC de tórax
Descripción de hallazgos: No han aparecido nuevos nódulos pulmonares. Los nódulos pulmonares pre existentes no han variado de tamaño, todos ellos menores de 10 mm. El árbol tráqueo bronquial principal se observa permeable. Calcificaciones parietales aórticas. Cámaras cardiacas de tamaño normal. No se observa derrame pericárdico. No se observa derrame pleural.
Impresión: Control de pequeños nódulos pulmonares bilaterales sin cambios significativos con respecto a examen previo.